TC de tórax
Descripción de hallazgos: Vía aérea principal permeable. No se observa focos de condensación. Incontables nódulos y micronódulos pulmonares bilaterales que se distribuyen en patrón aleatorio de forma difusa en ambos campos pulmonares, de predominio basal, impresionan de significativo mayor número que en examen previo. No se observa derrame pleural. Grandes vasos mediastínicos permeables y de calibre conservado. Leve dilatación de arteria bronquial, mide 2,5 mm. Corazón de tamaño normal. Linfonodos hiliares derechos levemente aumentados de tamaño. No se observa adenopatías mediastínicas. Signos de tiroidectomía total. Esqueleto torácico sin lesiones destructivas.
Impresión: Patrón nodular pulmonar bilateral de tipo miliar, que ha aumentado significativamente respecto a examen previo, compatible con diseminación secundaria hematógena.